Informe de TC de tórax
Antecedentes clínicos: Falla cardíaca derecha. Signos obstructivos bronquiales.
Descripción de hallazgos: Tráquea y bronquios permeables. Leve engrosamiento de paredes bronquiales, especialmente los lóbulos inferiores asociado a opacidades nodulares con atenuación en vidrio esmerilado en el lóbulo superior derecho. No se observan focos de condensación o nódulos mayores de 3 mm. No se observan signos de una enfermedad intersticial. Derrame pleural bilateral leve, sin signos de tabicación. Atelectasia pasiva de lóbulos inferiores en relación al derrame. Corazón aumentado de tamaño. Aorta torácica de trayecto y calibre conservado. Placas de calcio en la pared aórtica y en arterias coronarias. Arteria pulmonar aumentada de calibre, mide 35 mm en el tronco, 32 mm de la rama derecha y 29 mm en la rama izquierda. No se observan adenopatías hiliares. Linfonodos mediastínicos levemente aumentados de tamaño. Lesión quística adyacente a los troncos arteriales supraaórticos y tronco venoso braquiocefálico izquierdo, de 3,7 cm de diámetro, de contorno bien delimitado y homogéneo. Pericardio de grosor conservado. Linfonodos cervicales inferiores y axilares normales. Esclerosis irregular del cuerpo vertebral de D3, de la escápula derecha, séptima y novena costilla izquierda. Ascitis.
Impresión: Opacidades nodulares en vidrio esmerilado en el lóbulo superior derecho y engrosamiento bronquial de aspecto inflamatorio. Cardiomegalia. Aumento de calibre de la arteria pulmonar. Leve derrame pleural bilateral y atelectasia pasiva en los lóbulos inferiores. Lesión quística del mediastino de aspecto no agresivo. Esclerosis ósea en los segmentos descritos, de aspecto infiltrativo y sospechoso de un compromiso secundario